ANTECEDENTES CLINICOS: Obs. TEP. Examen limitado por artefactos de movimiento respiratorio, lo que limita la evaluación de ramas subsegmentarias en lóbulos inferiores. Se tiene un adecuado contraste de la arteria pulmonar y sus ramas. El tronco de la arteria pulmonar mide 2.4 cm de diámetro. Como variante anatómica se observa arteria subclavia derecha aberrante que nace de la aorta descendente. No identifico defectos de llene sugerentes de trombos. Árbol tráqueo bronquial principal permeable. Aorta de calibre normal. No observo linfonodos mediastínicos aumentados de tamaño. Corazón de tamaño normal.
Impresión diagnóstica: Examen negativo para tromboembolismo pulmonar.